TC DE TÓRAX
HALLAZGOS: Vía aérea principal permeable. Gran masa pulmonar en lóbulo superior izquierdo que mide 86 x 116 mm en sus diámetros transversos máximos por 113 mm en su eje cefalocaudal., presenta contornos lobulados, algunas imágenes de broncograma aéreo y realce heterogéneo. Esta lesión amputa bronquios y estructuras vasculares arteriales y venosas principalmente del segmento anterior. Contacta el mediastino anterior en su región más superior así como la pared torácica en su aspecto apical y anterolateral ,y destruye la parte de la tercera costilla izquierda, observando tejido de partes blandas por fuera del plano costal. Nódulos satélites de la lesión principal, que muestran similares características, con dos de mayor tamaño en el segmento ápico posterior y en el segmento superior de lóbulo inferior izquierdo, este último de 20 mm con cavitaciones y lesiones quísticas adyacentes. Opacidades reticulares periféricas con compromiso asimétrico en lóbulos inferiores y de predominio derecho, asociadas a bronquiectasias, bronquiolectasias por tracción y escaso vidrio esmerilado. Existen regiones de respeto subpleural. Enfisema paraseptal sustancial. No se observa derrame pleural Aorta torácica de calibre conservado, con placas ateromatosas. Tronco de la arteria pulmonar de calibre normal. Compresión de la vena subclavia izquierda por la masa cercano a su confluencia. Corazón de tamaño conservado. Pericardio sin alteraciones. Calcificaciones coronarias. Adenopatías prevasculares y axilares izquierdas, miden hasta 12 mm de eje menor. Linfonodos calcificados en hilio derecho. Cambios degenerativos en columna dorsal.
IMPRESIÓN: Gran masa pulmonar de aspecto neoplásico en lóbulo superior izquierdo, con compromiso broncovascular y de la pared torácica. Adenopatías mediastínicas ipsilaterales. Compromiso reticular de predominio basal y derecho, con elementos de fibrosis, de patrón indeterminado. Leve enfisema pulmonar. Ateromatosis aórtica y coronaria.